TC de tórax

Descripción de hallazgos:
Arbol traqueobronquial principal permeable. Bronquiectasias cilíndricas finas en ambos lóbulos inferiores. Leve enfisema de distribución paraseptal, y predominio en lóbulos superiores. Nódulo de 1,5 mm en segmento apical del lóbulo superior derecho. Nódulo de 3 mm en segmento basal lateral del lóbulo inferior izquierdo, estos dos nódulos descritos son no calcificados. Nódulo parcialmente calcificado en segmento basal lateral del lóbulo inferior izquierdo. No observo masas pulmonares. En mediastino la aorta y la arteria pulmonar son de calibre normal, extensa calcificación ateromatosa aórtica. Corazón de tamaño normal. No observo alteraciones pericárdicas.

Impresión:
Pequeños nódulos pulmonares de naturaleza indeterminada. Leve enfisema. Bronquiectasias en lóbulos inferiores.